HALLAZGOS:
Tráquea y bronquios permeables y de calibre normal. Pequeños focos de densidad en vidrio esmerilado de distribución peribronquial en el lóbulo superior y lóbulo inferior derecho. En el pulmón izquierdo se observa un pequeño foco periférico en el segmento posterior y una opacidad nodular de 5 mm. No se observan lesiones cavitadas. Superficies pleurales normales. La aorta ascendente mide 39 mm y la aorta descendente 28 mm. El tronco de la arteria pulmonar principal mide 28 mm. Corazón de tamaño normal. Pericardio sin alteración. Linfonodos mediastínicos normales.

IMPRESIÓN DIAGNÓSTICA:
Pequeños focos en vidrio esmerilado del parénquima concordantes con compromiso pulmonar por enfermedad de Wegener.